Tomografía computada de tórax
Hallazgos: Árbol tráqueo-bronquial principal permeable. Grandes vasos mediastínicos de trayecto y calibre normal. Pulmones bien insuflados, sin imágenes de condensación. Nódulo subpleural de 4 mm izquierdo en el lobulo inferior Nódulo polilobulado a nivel del segmento basal medial del lóbulo inferior izquierdo, de 8 mm. 2 nódulos de 2 mm en segmento posterior del LSD paracisurales. Varios nódulos calcificados bilaterales. No se observa derrame pleural. No se observa linfonodos mediastínicos aumentados de tamaño. Corazón muestra crecimiento biauricular. Placas de ateroma calcificadas a nivel de la aorta y las coronarias.
Impresión: Múltiples nódulos pulmonares bilaterales, el de mayor tamaño en LII. Ateromatosis aortica y coronaria. Cardiomegalia.